INFORME DE TC DE TÓRAX

DESCRIPCIÓN DE HALLAZGOS:
Tráquea y bronquios permeables, de calibre normal. Enfisema pulmonar de predominio centro-lobulillar mayor en los lóbulos superiores. No se observan focos de condensación ni nódulos. Superficies pleurales normales, sin derrame. Grandes vasos de trayecto y calibre conservado. Corazón de tamaño normal. Pericardio sin alteraciones. Linfonodos hiliares y mediastínicos de tamaño normal.

IMPRESIÓN DIAGNÓSTICA:
Enfisema pulmonar. Examen sin hallazgos sugerentes de diseminación secundaria en el tórax.